TC DE TÓRAX

HALLAZGOS:
Tráquea y bronquios principales permeables. Examen confirma un compromiso pulmonar difuso caracterizado por opacidad reticular fina intra lobulillar de distribución preferentemente cortical, sin gradiente ápico basal significativo. En ambos lóbulos inferiores hay pequeños nódulos subpleurales de menos de 5 mm, y un nódulo en la cisura menor derecha aplanado de 6 mm. No observo áreas de panalización. Nódulo en vidrio esmerilado de 5 mm en el lóbulo superior derecho. Corazón y vasos del mediastino de calibre y trayecto normal. No observo adenopatías mediastínicas ni supra claviculares. No hay derrame pleural ni pericárdico.

IMPRESIÓN:
Hallazgos consistentes con enfermedad pulmonar difusa leve, con patrón de posible UIP. Pequeños nódulos pulmonares de aspecto indeterminado.